Informe de TC de tórax
Hallazgos: Árbol traqueo-bronquial principal permeable. Pulmones adecuadamente insuflados, sin imágenes de condensación. Estabilidad del nódulo pulmonar sólido de 5 mm ubicado en el segmento superior del LID (imagen 155). No han aparecido nódulos sospechosos. Trazas de enfisema centrolobulillar, sin cambios. Superficies pleurales y pericardio sin alteraciones. Corazón de tamaño normal. Grandes vasos mediastínicos de trayecto y calibre normales. No se observan linfonodos mediastínicos ni axilares aumentados de tamaño. Esqueleto torácico sin lesiones infiltrativas ni traumáticas. Reservorio de quimioterapia en región pectoral derecha con extremo del catéter en unión cavo-atrial.
Impresión: Estabilidad del nódulo pulmonar derecho. No han aparecido otros nódulos pulmonares. Resto del estudio sin variaciones significativas.